Informe de TC de tórax

Descripción de hallazgos:
Tráquea y bronquios principales permeables. Escasas secreciones traqueales. No se identifican imágenes de condensación ni nódulos pulmonares sospechosos. Pericardio fino. No se observa derrame pleural. Grandes vasos mediastínicos de calibre y trayecto conservados. Como variante la arteria vertebral izquierda se origina del arco aórtico. Pequeña calcificación en plano valvular aórtico. Corazón de tamaño normal. No se observan linfonodos mediastínicos ni axilares mayores de 10 mm. Pequeño linfonodo en espacio prevascular de 5 mm y cervicales bajos bilaterales y periesofágico de hasta 6 mm. Esqueleto torácico sin lesiones de aspecto infiltrativo ni destructivo evidentes. Pequeña hernia hiatal por deslizamiento. En los segmentos visualizados del abdomen se identifican pequeña lesiones hepáticas de hasta 13 mm redondeadas y con densidad líquida, posiblemente quísticas ni granulomas calcificados en el vaso..

Impresión diagnóstica:
Examen sin hallazgos patológicos significativos. En particular no se identifican signos sugerentes de compromiso pulmonar intersticial.